Informe de TC de tórax
Descripción de hallazgos: Tráquea y bronquios principales permeables. En el parénquima pulmonar se advierte compromiso difuso caracterizado por innumerables nódulos, de distintos tamaños, distribuidos en forma homogénea en ambos campos pulmonares, extensas áreas de aumento de la densidad en vidrio esmerilado predominando en la región central del campo pulmonar derecho y segmento anterior del lóbulo superior izquierdo, y focos de condensación comprometiendo los segmentos basales de ambos lóbulos inferiores, con broncograma aéreo, respecto del estudio previo hay franca progresión del compromiso pulmonar. En el segmento ápico posterior del lóbulo superior izquierdo se advierte una lesión espiculada de aproximadamente 14 mm. No observo áreas de panalización, ni opacidades en árbol en brote. Ocupación de ambos senos costofrenicos, dado que no usó contraste no se logra determinar si corresponde a condensación de parénquima pulmonar o engrosamiento pleural. A nivel del mediastino hay múltiples adenopatías. La aorta torácica presenta extenso compromiso ateromatoso con placas calcificadas, dilatación aneurismática de la aorta infrarrenal que alcanza un diámetro de 4 cm. En los cortes que incluyen abdomen se aprecia una lesión quística, que impresiona de origen pancreático a nivel del cuerpo de 6.5 cm, con elementos metálicos adyacentes. Clips quirúrgicos en el área vesicular. Aneurisma de paredes calcificadas en el hilio renal derecho.
Impresión: El patrón de compromiso pulmonar puede corresponder a TBC miliar avanzada o a enfermedad neoplásica diseminada, considerar estudio histológico. Aneurisma de la aorta infrarrenal. Lesión quística del saco menor, probablemente de origen pancreático.